Tomografía computada de tórax
Hallazgos: Árbol traqueobronquial principal permeable. No se observa focos de condensación. Nódulos pulmonares sólido de 5 mm en el segmento lateral del lóbulo medio (imagen 220), de 3 mm en el segmento basal anterior LID (imagen 224), de 4 mm en el segmento basal lateral del LID (imagen 210) y de 3 mm en el segmento basal posterior del LII (imagen 243), todos ellos sin cambios respecto estudio previo. No se observan otros nódulos pulmonares de reciente aparición. Quiste aéreo subpleural del lóbulo inferior derecho de significativo menor tamaño, actualmente alcanza un diámetro de 17 mm (previamente a 47 mm). Bandas atelectásicas bibasales. Sin derrame pleural ni engrosamientos pleurales. Grandes vasos mediastínicos de trayecto calibre habitual. Ateromatosis cálcica de aorta y arterias coronarias. No se observa linfonodos mediastínicos aumento de tamaño. No han aparecido lesiones óseas de aspecto agresivo. Pequeños nódulos hipodensos tiroideos bilaterales.
Impresión: Disminución de tamaño de bula del LID. Resto del estudio sin cambios significativos.